TOMOGRAFÍA COMPUTADA DE TÓRAX
DESCRIPCIÓN DE HALLAZGOS: Artefacto de movimiento que limita la evaluación del estudio, en estas condiciones: Adecuada opacificación de la arteria pulmonar y sus ramas. Se observan múltiples defectos de llene en el árbol arterial pulmonar en forma bilateral, a derecha comprometiendo ramas principal y segmentarias para los segmentos basales posteriores y laterales, y del lóbulo medio; y a izquierda en la rama para los segmentos lingulares. Tronco de la arteria pulmonar de 33 mm de diámetro. Corazón de tamaño aumentado a expensas de crecimiento de ambas aurículas, con una relación VD/VI menor a 1. Aorta y vasos supraaórticos con múltiples placas ateromatosas, algunas calcificadas. Linfonodos paratraqueales superiores e inferiores derechos aumentados de tamaño de hasta 13 mm, posiblemente reactivos. Derrame pleural bilateral, leve a derecha y laminar a izquierda. Vía aérea central permeable. Opacidades en vidrio esmerilado de distribución bilateral, de predominio en las bases, asociado a engrosamiento septal liso de distribución gravitacional y peribroncovascular, puede estar en contexto de congestión pulmonar y/o compromiso inflamatorio infeccioso. Esqueleto torácico sin lesiones destructivas evidentes. Bocio. Colecistolitiasis.
IMPRESIÓN: Tromboembolismo pulmonar bilateral de aspecto reciente, con signos de sobrecarga de cavidades derechas. Opacidades en vidrio esmerilado bilaterales asociado a engrosamiento septal liso. Considerar congestión pulmonar y menos probablemente compromiso inflamatorio-infeccioso. Correlacionar. Adenopatías mediastínicas, posiblemente reactivas. Cardiomegalia. Ateromatosis aórtica y de vasos supraaórticos. Derrame pleural bilateral, mayor a derecha. Bocio. Colecistolitiasis.